TC de tórax
Descripción de hallazgos: Adquisición en espiración, lo que limita la calidad del estudio, así como el artefacto de movimiento respiratorio. Vía aérea principal permeable. Persisten condensación y atelectasia parcial de lóbulos inferiores y pequeño foco de condensación periférico de la língula, sin variaciones significativas respecto a examen previo. Derrame pleural derecho leve, de discreta menor cuantía que en examen previo. Estructuras del mediastino, nódulos de partes blandas y esqueleto óseo torácico sin variaciones.
Impresión: Examen sin cambios significativos respecto a estudio previo.